INFORME DE TC DE TÓRAX
HALLAZGOS: Árbol traqueo bronquial principal permeable. No se observa focos de condensación. Nódulo de 2 mm en el segmento anterior de lóbulo superior izquierdo (imagen 85). Un nódulo poligonal en la cisura mayor de 3 mm, probablemente linfonodo. Nódulo de 4 mm en el segmento medial del lóbulo medio (imagen 175). No se identifica nódulos sospechosos. Superficies pleurales y pericardio sin alteraciones. Corazón de tamaño normal. Grandes vasos mediastínicos de calibre y trayecto habituales. No se identifica linfonodos mediastínicos aumentados de tamaño. En ventana ósea no se identifica lesiones traumáticas ni destructivas.
IMPRESIÓN DIAGNÓSTICA: Examen sin hallazgos de significado patológico.